Tomografía computada de tórax

Hallazgos:
Artefacto de movimiento en las bases pulmonares, que limita la evaluación al examen. Árbol traqueo-bronquial principal permeable. Pulmones adecuadamente insuflados, sin imágenes de condensación, opacidades en vidrio esmerilado ni nódulos mayores de 5 mm. Opacidad lineal en el segmento superior del LSD, de aspecto atelectásico. Enfisema paraseptal leve y trazas de enfisema centroacinar en lóbulos superiores . Derrame pleural laminar derecho. Lesión quística mediastínica adyacente al pericardio anterior de aproximadamente 47 x 20 x 42 mm. Corazón de tamaño normal. No se observa derrame pericárdico. Grandes vasos mediastínicos de trayecto y calibre normales. Ateromatosis parcialmente calcificada de vasos supraaórticos y aorta. No se observan linfonodos mediastínicos aumentados de tamaño. Esqueleto torácico sin lesiones de aspecto agresivo. Lesión esclerótica en el cuerpo vertebral de C5 de aspecto no agresivo, sugerente de foco de enostosis. Porciones visibles del hígado se observan aumentadas de tamaño.

Impresión diagnóstica:
Examen sin evidencias de neumonía. Enfisema pulmonar. Derrame pleural laminar derecho. Lesión quística mediastínica, que podría corresponder a un quiste pericárdico. Ateromatosis aórtica y supra aórtica. Hepatomegalia.